TC de tórax

Hallazgos:
Árbol traqueo-bronquial principal permeable. Pulmones sin imágenes de condensación. Algunas tenues opacidades micronodulares centrolobulillares mal definidas periféricas en los lóbulos superiores, que impresionan corresponder a bronquiolitis respiratoria en relación con hábito tabáquico. Pequeños nódulos pulmonares de 2 mm en segmento anterior del lóbulo superior derecho (imagen 109) y en el segmento posterior del mismo lóbulo (imagen 86). Número de 6 mm en el segmento apical del lóbulo superior derecho (imagen 77). Superficies pleurales y pericardio sin alteraciones. Corazón de tamaño normal. Grandes vasos mediastínicos de trayecto y calibre normales. Calcificaciones parietales en aorta descendente. No se observa linfonodos mediastínicos aumentados de tamaño. Esqueleto torácico sin lesiones destructivas ni infiltrativas evidentes. Tiroides no visualizada. Hernia hiatal con contenido adiposo y fondo gástrico ascendido al tórax. Opacidad mamaria izquierda de 30 mm, parcialmente visible en este estudio, puede corresponder a tejido glandular.

Impresión:
Pequeños nódulos pulmonares derechos, inespecíficos. Hernia hiatal. Ateromatosis aórtica.